Tomografía computada de tórax

Descripción de hallazgos:
Marcapasos en región pectoral izquierda con extremos distales a nivel del ventrículo derecho. Arbol tráqueo bronquial principal permeable. Leve dilatación de la aorta ascendente mide 4.1 cm. en el eje mayor. Dilatación del tronco de la arteria pulmonar, mide 3.3 cm. Pulmones bien insuflados sin focos de condensación. Nódulo de 2 mm en el segmento lateral del lóbulo medio. Nódulo de 2 mm. en el segmento apical del lóbulo superior derecho. Nódulo de 4 mm. en el segmento ápico posterior del lóbulo superior izquierdo. No se observan linfonodos mediastínicos aumentados de tamaño. No se observa derrame pleural ni neumotórax. Corazón aumentado de tamaño. Leve derrame pericárdico. Nódulos tiroídeos, el mayor de ellos mide 12 mm.

Impresión:
Nódulos pulmonares de características indeterminadas. Dilatación del tronco de la arteria pulmonar que podría estar en el contexto de hipertensión pulmonar. Leve dilatación de la aorta ascendente. Cardiomegalia. Leve derrame pericárdico. Nódulos tiroídeos.